Tomografía computada de tórax
Antecedentes clínicos: Asma.
Hallazgos: Vía aérea permeable. No se observan focos de condensación o nódulos mayores de 5 mm. Banda atelectásicas subsegmentarias basales posteriores. No se observa derrame pleural. Aorta de trayecto y calibre normal. Arteria pulmonar aumentada de calibre, mide 31 mm. Flujo venoso abdominal a través del sistema ácigos. Corazón de tamaño normal. Linfonodos hiliares y mediastínicos de tamaño normal. Pequeña hernia hiatal. Estructura ósea sin lesiones destructivas o infiltrativas. Espondilosis y acentuación de la cifosis dorsal. Quistes renales. Lesión lipomatosa de pared abdominal parcialmente visible en este estudio.
Impresión diagnóstica: Aumento de calibre de la arteria pulmonar que puede estar en contexto de hipertensión pulmonar. Pequeña hernia hiatal.